TC de tórax

Hallazgos:
Vía aérea principal permeable. Bronquio traqueal derecho para el segmento apical del lóbulo superior, como variante anatómica. No se observa focos de condensación ni nódulos pulmonares sospechosos. No se observa derrame pleural. Corazón de tamaño normal. Pericardio sin alteraciones. Grandes vasos mediastínicos de calibre y trayecto conservados. No se observa linfonodos mediastínicos aumentados de tamaño. Tejido tímico en mediastino anterior, sin variaciones. Esqueleto torácico sin lesiones de aspecto agresivo. Leve incurvación escoliótica de la columna dorsal superior, de convexidad izquierda. Fusión parcial de cuerpos vertebrales cervicales inferiores y dorsales medios. Puente óseo entre primer y segundo arco costales derechos.

Impresión:
Sin evidencias de diseminación intratorácica de primario conocido.